Informe de TC de tórax
Hallazgos: Vía aérea principal permeable. Trazas de enfisema pulmonar centroacinar. No se observan focos de condensación ni nódulos sospechosos. Banda atelectásica subsegmentaria lingular inferior. No se identifica derrame pleural ni pericárdico. Corazón de tamaño normal. Grandes vasos mediastínicos permeables y de calibre normal. Ateromatosis aórtica en el arco, sin cambios. Signos de oclusión antigua de la vena yugular interna izquierda. No se observa linfonodos mayores de 10 mm. No han aparecido lesiones óseas de aspecto agresivo. Estabilidad de tamaño de las lesiones escleróticas compatibles con focos de enostosis escapular derecha y en el aspecto ántero-lateral de la sexta costilla ipsilateral. Cambios degenerativos de la columna dorsolumbar.
Impresión diagnóstica: Examen sin evidencia de diseminación torácica de primario conocido. Mínimo enfisema pulmonar. Ateromatosis aórtica. Trombosis crónica de la vena yugular interna izquierda.